TC de tórax
Hallazgos: Vía aérea principal permeable. Nódulo sólido de 4 mm. en segmento basal anterior del LID. (img.94). Nódulo sólido de 3 mm en segmento medial de LM. (img. 93). No se observan focos de condensación ni derrame pleural. Superficies pleurales y pericárdicas sin alteraciones. Corazón de tamaño normal. Grandes vasos mediastínicos de calibre normal. Calcificaciones parietales en el arco aórtico. No se observan linfonodos mediastínicos de más de 10 mm. de diámetro. Esqueleto toracico sin alteraciones destructivas.
Impresión diagnóstica: Nódulos pulmonares solidos de naturaleza indeterminada